Informe de TC de tórax
Hallazgos: Se logra adecuado contraste a nivel de arteria pulmonar y ramas segmentarias. Defectos de llene centrales endoluminales, en ramas pulmonares arteriales segmentarias del lóbulo inferior izquierdo, compatibles con trombos. Arteria pulmonar mide 23 mm y aorta ascendente mide 30 mm, ambas de calibre. Cámaras cardiacas de tamaño normal, con relación VD/VI menor a 1. Pericardio sin alteraciones. Grandes vasos mediastínicos de trayecto y calibre normal. Árbol tráqueo-bronquial principal permeable. Engrosamiento de las paredes bronquiales. Ateromatosis cálcica de vasos supraaórticos, aorta y de arterias coronaria. Retículo intralobulillar periférico, con gradiente apicobasal, asociado a vidrio esmerilado de distribución predominante peribroncovascular, con algunas otras áreas parchadas de distribución periféricas hacia ambos lóbulos inferiores. No se observan áreas de panalización. Nódulo sólido de 8 mm cisural izquierdo (imagen 141) Nódulo de 5.5 mm en el lóbulo medio (imagen 145) No se identifica derrame pleural. Calcificaciones pleurales apicales bilaterales, de aspecto residual. No se observa linfonodos mediastínicos aumentados de tamaño. Pequeña lesión lítica del cuerpo vertebral de T7, de 7 mm, de aspecto imagenológico no agresivo. Hernia hiatal por deslizamiento.
Impresión: Compatible con tromboembolismo pulmonar, de aspecto agudo, para las ramas segmentarias del lóbulo inferior izquierdo, sin signos de sobrecarga de cavidades derechas. Signos de enfermedad pulmonar difusa, con elementos de inconsistencia con UIP. Pequeños nódulos pulmonares, inespecíficos. Ateromatosis cálcica aorto-coronaria y de vasos supraaorticos Hernia hiatal por deslizamiento.